Informe de TC de tórax
Hallazgos: El compromiso pulmonar difuso no presenta cambios al comparar con estudio previo. Se compara los nódulos ubicados en los siguientes segmentos: SEGMENTO 05/09/2011 05/10/2011 05/12/2011 30/01/2012 Posterior del lóbulo inferior derecho 6.1 mm 6.2 mm 7.6 mm 8.6 Superior del lóbulo inferior izquierdo 6.0 mm 5.9 mm 7,0 mm 8.1 Lateral del lóbulo inferior izquierdo 5.0 mm 5.3 mm 6.5 mm 6.7 Restos de los nódulos visualizados en estudio anterior están presentes y también presentan leve aumento de tamaño. No se observan focos de consolidación pulmonar. Superficies pleurales normales. Grandes vasos de configuración y calibre conservado. Corazón de tamaño normal.
Impresión diagnóstica: Compromiso pulmonar difuso sin variaciones. Nódulos pulmonares con leve aumento de tamaño al comparar con estudio del 05 de Dicembre del 2011.